Hallazgos: Árbol tráqueo bronquial principal permeable. No se observa foco de condensación. No se observa nódulos mayores de 4 mm de diámetro. No se observa derrame pleural. Corazón de tamaño normal. Pericardio sin alteraciones. Grandes vasos mediastínicos de trayecto y calibre conservado. Placas ateromatosas parcialmente calcificadas en aorta, troncos supraaórticos, coronaria izquierda y en relación a la válvula aortica. No se observa linfonodos mediastínicos mayores de 10 mm de diámetro menor. No se observa lesiones óseas traumáticas ni destructivas evidentes. Esófago - entero anastomosis permeable. Reservorio de quimioterapia en pared torácica derecha con catéter con extremo distal en vena cava superior.
Impresión: Examen sin evidencias de diseminación torácica de primario conocido. Ateromatosis aortocoronaria.